TC DE TÓRAX

DESCRIPCIÓN DE HALLAZGOS:
Vía aérea principal permeable. Atelectasias segmentarias en el lóbulo inferior derecho. No se observa condensaciones. Nódulo sólido de 3 mm en el segmento superior del lóbulo inferior derecho (imagen 123). Otros pequeños nódulos pulmonares bilaterales calcificados, benignos. Derrame pleural laminar derecho. Grandes vasos mediastínicos de calibre normal. Corazón de tamaño normal, sin derrame pericárdico. Calcificaciones en arterias coronarias. Linfonodos mediastínicos de tamaño normal, algunos calcificados. Calcificaciones en aorta descendente. Esclerosis difusa e irregular del cuerpo vertebral de L2. Aumento de la densidad del tejido adiposo de la raíz del mesenterio, asociado la presencia de pequeñas adenopatías. Catéteres tipo pigtail en ambas pelvis renales.

IMPRESIÓN:
Pequeño nódulo pulmonar del lóbulo inferior derecho, de naturaleza indeterminada. Atelectasias basales derechas. Derrame pleural laminar derecho. Ateromatosis aortocoronaria. Compromiso esclerótico de L2, que puede ser de origen secundario.